Tomografía computada de tórax

Hallazgos:
Árbol traqueo bronquial principal permeable. Muy escasas bulas aisladas. No observo focos de condensación ni nódulos pulmonares mayores de 4 mm. Atelectasias subsegmentarias bibasales y de la língula. No observo derrame pleural. Grandes vasos del mediastino permeables y de calibre conservado. Corazón de tamaño normal. No observo derrame pericárdico. No observo linfonodos mediastínicos aumentados de tamaño. Esqueleto torácico sin lesiones traumáticas ni infiltrativas evidentes.

Impresión diagnóstica:
Examen sin hallazgos de significado patológico específico.